Informe de TC de tórax
Descripción de hallazgos: Arbol traqueo bronquial principal permeable. Parenq uima pulmonar de estructura normal, sin focos de condensación ni nódulos pulmonares. Superficies pleurales sin alteraciones. No se observa derrame pleural. Grandes vasos mediastinicos sin alteraciones. Corazon de tamaño normal. Pericardio sin alteraciones. Linfonodos mediastinicos de tamaño normal. Esqueleto toráxico sin alteraciones.
Impresión: Examen sin hallazgos de significado patológico.